Informe de TC de tórax
Hallazgos: Examen limitado por artefacto de movimiento respiratorio, especialmente en las bases, que disminuye la calidad de imagen. Vía aérea principal permeable, con paredes engrosadas en forma difusa. No se observa focos de condensación ni nódulos pulmonares. Leve enfisema pulmonar paraseptal. No se observa derrame pleural. Reservorio de quimioterapia en región pectoral derecha con extremo distal de catéter en vena cava superior. No se observaron adenopatías. Algunos linfonodos mediastínicos calcificados. Corazón de tamaño normal, no se observa derrame pericárdico. Grandes vasos mediastínicos de calibre conservado. Calcificaciones parietales aórticas. Sin lesiones óseas de carácter agresivo.
Impresión: Sin evidencias de diseminación torácica. Ateromatosis aórtica. Leve enfisema pulmonar.